Hallazgos:
Examen técnicamente adecuado, con buena opacificación de la arteria pulmonar y sus ramas. No se observan defectos de llene en el árbol arterial pulmonar compatibles con trombos. Tronco de la arteria pulmonar de 28 mm de diámetro. Cámaras cardiacas de tamaño conservado, con relación VD/VI < 1. Grandes vasos mediastínicos de calibre conservado. Extensas placas hipodensas y calcificadas en aorta descendente, algunas de ellas impresionan inestables. No se observan linfonodos mediastínicos aumentados de tamaño. Superficies pleurales y pericardio sin alteraciones. Árbol traqueo-bronquial principal permeable. Disminución de volumen de lóbulos inferiores. Extensos focos de vidrio esmerilado y consolidaciones de distribución predominantemente periférica, algunas peribroncovasculares, que comprometen todos los lóbulos y se asocian a engrosamiento septal, dando apariencia "en empedrado". Se observan algunas bandas subpleurales. Espondilosis dorsal.

Impresión:
Examen sin evidencias de tromboembolismo pulmonar. Hallazgos compatibles con patrón típico para neumonía por COVID 19. Extensa ateromatosis aórtica.